TC DE TÓRAX
DESCRIPCIÓN DE HALLAZGOS: Tráquea y bronquios principales permeables. Marcado ascenso del hemidiafragma derecho. No se observa imágenes de condensación. Atelectasia subsegmentaria en el lóbulo inferior derecho. Nódulos pulmonares de 3 mm en el segmento anterior del lóbulo superior derecho y segmento superior del lóbulo inferior izquierdo. No se observa derrame pleural ni neumotórax. Grandes vasos mediastínicos de trayecto y calibre normales, con algunas placas de ateroma calcificadas parietales aórticas. Corazón de tamaño normal. Linfonodos mediastínicos e hiliares de tamaño normal. Pequeña hernia diafragmática posterior bilateral con contenido adiposo.
IMPRESIÓN: Hallazgos sugerentes de parálisis diafragmática derecha con atelectasia subsegmentaria del lóbulo inferior. Pequeños nódulos pulmonares bilaterales de naturaleza indeterminada. Ateromatosis cálcica aórtica.